TC de tórax
Antecedentes clínicos: Cáncer de la unión gastroesofágica, evaluar respuesta a tratamiento (radioterapia). Se compara con examen de mayo de 2018.
Descripción de hallazgos: Vía aérea principal permeable. No se observa focos de condensación. Ha aparecido un nódulo pulmonar sólido de 4 mm en la língula (imagen 179). No se observa derrame pleural. Grandes vasos mediastínicos permeables y de calibre conservado. Reservorio de quimioterapia región pectoral derecha, con extremo distal de catéter en vena cava superior. Corazón de tamaño conservado. No se observa derrame pericárdico. No se observa adenopatías mediastínicas. Linfonodo hiliar derecho de 7 mm, sin cambios, inespecífico. Tiroides levemente aumentada de tamaño de forma difusa. No se observa lesiones óseas infiltrativas.
Impresión: Aparición de pequeño nódulo pulmonar en la língula.